Informe de TC de tórax

Hallazgos:
Árbol tráqueo-bronquial principal permeable. Grandes vasos mediastínicos de trayecto y calibre normal. Pulmones bien insuflados, sin sombras de condensación. Nódulos calcificados de aspecto benigno en lóbulo superior derecho e inferior izquierdo. Nódulo de 2 mm en lóbulo superior derecho de naturaleza indeterminada. Enfisema paraseptal subpleural leve en ambos lóbulos superiores. No se observa derrame pleural. No se observa linfonodos mediastínicos aumentados de tamaño. Corazón de tamaño normal.

Impresión diagnóstica:
Pequeño nódulo pulmonar de naturaleza indeterminada. Enfisema leve.